TC de tórax

Hallazgos:
Vía aérea principal permeable. No se observa imágenes de condensación ni nódulos sospechosos. Superficies pleurales y pericardio sin alteraciones. Corazón de tamaño normal. Grandes vasos mediastínicos de calibre y trayecto conservados. No se identifican linfonodos mediastínicos aumentado de tamaño. No se observan lesiones óseas infiltrativas ni destructivas. Nódulo tiroideo derecho hipodenso de 7 mm.

Impresión:
Sin evidencia de diseminación torácica. Nódulo tiroideo derecho.